Informe de TC de tórax

Hallazgos:
Se obtiene contraste solo moderado de la arteria pulmonar, pero suficiente para diagnóstico. El tronco de la arteria pulmonar se observa de calibre en límite normal superior (3 cm.). No se observa defecto de llene sugerente de trombo hasta ramas segmentarias. Focos de condensación en ambos lóbulos inferiores, con broncograma aéreo. No se observa derrame pleural. Cámaras cardíacas de tamaño normal. Relacion VD VI menor a 1.

Impresión:
Examen negativo para tromboembolismo pulmonar. Focos de condensación en ambos lóbulos inferiores.